TC de tórax
Hallazgos: Vía aérea principal permeable. No se observa focos de condensación ni áreas de vidrio esmerilado. Tampoco nódulos pulmonares ni derrame pleural. Grandes vasos mediastínicos de calibre normal. Corazón de tamaño normal. No se observa derrame pericárdico. Sin lesiones óseas de carácter agresivo ni adenopatías.
Impresión: Examen sin hallazgos patológicos.